Tomografía computada de tórax

Descripción de hallazgos:
Arterias carótidas comunes y subclavias sin alteraciones. Aorta torácica permeable, sin imágenes de disección o hematomas. Aorta ascendente y arco aórtico de calibre normal. Placas de ateroma cálcica en la raíz aórtica y no cálcica en el arco. Arterias coronarias con adecuada emergencia, y algunas placas cálcicas. Aorta torácica descendente de calibre normal, con diámetro máximo de 29 mm. Placas de ateroma cálcica y no cálcica en su trayecto, identificándose placa de aspecto ulcerado en su tercio distal supradiafragmático. La aorta torácica descendente tiene un diámetro de 29 mm a nivel del diafragma. El tronco de la arteria pulmonar mide 26 mm. Corazón de tamaño normal, sin derrame pericárdico. No se observan linfonodos en el mediastino que midan más de 10 mm. Sin derrame pleural. Árbol traqueobronquial principal permeable. No se observan focos de condensación. Nódulo pulmonar de 3 mm en el segmento medial del LM (imagen 167), y otro nódulo del mismo tamaño en el segmento basal medial del LII (imagen 277). Banda atelectásica subsegmentaria en el lóbulo medio. Enfisema paraseptal bilateral leve y trazas de enfisema centrolobulillar. Esqueleto óseo sin lesiones de aspecto agresivo.

Impresión:
Ateromatosis cálcica aortocoronaria. Enfisema paraseptal leve y trazas de enfisema centrolobulillar.